Tomografía computada de tórax
Descripción de hallazgos: Vía aérea central permeable. Engrosamiento septal liso que compromete todos los lóbulos mayor hacia las bases, asociado a áreas en vidrio esmerilado de predominio peribroncovascular. No se observan focos de condensación ni nódulos pulmonares sospechosos. Leve derrame pleural bilateral. Corazón levemente aumentado de tamaño, de predominio de cavidades izquierdas. Calcificaciones de arterias coronarias. Leve derrame pericárdico. Grandes vasos mediastínicos de trayecto y calibre normales. Placas de ateroma cálcicas en arco aórtico y troncos supraaórticos. Adenopatías mediastínicas paratraqueales inferiores derechas de hasta 16 mm, subcarinales de hasta 15 mm, aortopulmonar de 14 mm e hiliares bilaterales de hasta 11 mm. Tiroides aumentada de tamaño en forma difusa. Disminución de la densidad hepática.
Impresión diagnóstica: Congestión pulmonar asociado a leve derrame pleural bilateral. Cardiomegalia de predominio izquierdo, asociado a leve derrame pericárdico. Ateromatosis aortocoronaria. Bocio tiroideo. Esteatosis hepática.